TC de tórax
Hallazgos de síndrome venolobar congénito conocido. Árbol traqueo-bronquial principal permeable. Banda cicatricial post lobectomía superior izquierda, sin cambios. Enfisema pulmonar de predominio centrolobulillar sin cambios. Se han resuelto los nódulos pulmonares descritos en el lóbulo superior derecho en el examen previo. Han aparecido opacidades parcheadas en vidrio esmerilado en el lóbulo superior izquierdo remanente, no visibles en estudio previo. No se identifican imágenes de condensación ni nódulos sospechosos. Superficies pleurales y pericardio sin alteraciones. Corazón en dextro-posición, sin cambios. Grandes vasos mediastínicos de trayecto y calibre normales. No se observan linfonodos mediastínicos aumentados de tamaño. Esqueleto torácico sin lesiones.
Impresión: Resolución de las dos imágenes nodulares del lóbulo superior derecho. Escasas opacidades en vidrio esmerilado en el lóbulo superior izquierdo, de aspecto inflamatorio. Resto del estudio sin variaciones.